TOMOGRAFÍA COMPUTADA DE TÓRAX

HALLAZGOS:
Árbol traqueobronquial principal permeable. Parénquima pulmonar adecuadamente insuflado, sin imágenes de condensación ni signos de compromiso intersticial. Corazón de tamaño conservado. Grandes vasos mediastino sin alteraciones significativas. Como variante anatómica la arteria vertebral nace como última rama del arco aórtico, en forma independiente, y existe origen conjunto de la innominada y la carótida izquierda. No hay adenopatías hiliares, mediastínicas ni supraclaviculares. No observo derrame pleural, ni pericárdico.

IMPRESIÓN:
Sin hallazgos de significado patológico específico.